TOMOGRAFÍA COMPUTADA DE TÓRAX
HALLAZGOS: Árbol traqueo bronquial principal permeable. En el segmento apical del lóbulo superior derecho se encuentra al menos 3 imágenes nodulares con diámetro inferior a 2 mm, en el segmento ápico posterior del lóbulo superior izquierdo se encuentra 4 imágenes de similares características, y en el segmento anterior de este mismo lóbulo una imagen de similar tamaño. Nódulo de 2 mm no calcificado en segmento superior del lóbulo inferior derecho. Nódulo de similares características y tamaño en segmento basal lateral del lóbulo inferior derecho. No se observa adenopatías mediastínicas. Aorta y arteria pulmonar de calibre normal. Calcificación ateromatosa del arco aórtico. No observo pericárdicas ni derrame pleural.
IMPRESIÓN: Diminutos nódulos pulmonares de aspecto tomográfico indeterminado, bilaterales.